TC DE TÓRAX

DESCRIPCIÓN DE HALLAZGOS:
Vía aérea principal permeable, con algunas secreciones en los bronquios fuentes y lobares. Engrosamiento difuso de las paredes bronquiales. Bronquiectasias varicosas en el segmento apical del lóbulo superior derecho. No se observa condensaciones ni nódulos sospechosos. Micronódulos poco definidos en la periferia de los lóbulos superiores. No se observa derrame pleural. Pequeña calcificación en la superficie pleural del lóbulo medio, inespecífica. Grandes vasos mediastínicos de calibre normal. Corazón de tamaño normal. No se identifica adenopatías. Esqueleto torácico sin lesiones de aspecto agresivo.

IMPRESIÓN:
Bronquiectasias en lóbulo superior derecho. Signos de bronquiolitis respiratoria, posiblemente en relación con hábito tabáquico.